Tomografía computada de tórax

Hallazgos:
Aorta torácica de calibre y trayecto conservados en todos sus segmentos, con algunas placas ateromatosas marginales. Medidas de la aorta: Segmento Medida (mm) Anillo valvular aórtico 24 x 21 Porción sinusal 32 /32/ 33 Unión sino-tubular 28 Aorta ascendente proximal 29 Aorta ascendente distal 25 Arco aórtico transverso 23.1 Arco aórtico distal 23 Istmo 22 Aorta descendente 21.8 Aorta infradiafragmática 18 Aorta a la altura del tronco celíaco 18 Aorta a la altura de la arteria mesentérica superior 17.3 Aorta a la altura de las arterias renales 17 Aorta infrarrenal - Troncos supraaórticos permeables. Placa de ateroma en la arteria subclavia izquierda, no significativa. El nacimiento de las arterias coronarias es normal. Tronco de la arteria pulmonar de 18 mm de diámetro. Corazón de tamaño normal. Linfonodos mediastínicos de tamaño normal. Superficies pleurales y pericardio sin alteraciones. Árbol traqueo-bronquial principal permeable. Pulmones adecuadamente insuflados, sin imágenes de condensación, Nódulo calcificado en segmento lateral del lóbulo medio, mide 5 mm. Esqueleto torácico sin lesiones.

Impresión diagnóstica:
Leve ateromatosis aórtica y de ramas supraaórticas.